Descripción de hallazgos:
Árbol tráqueo-bronquial principal permeable. Grandes vasos mediastínicos de trayecto y calibre normal. Pequeñas placas calcificadas aorticas Escaso enfisema centrolobulillar bilateral y algunas imágenes paraseptales apicales. Opacidad en vidrio esmerilado en el lóbulo superior izquierdo ( imagen 63). No se observa imágenes de condensación ni nódulos de aspecto sospechoso. Finas bandas atelectasicas basales derechas bilaterales. Superficies pleurales. No se observa derrame pleural. No se observa linfonodos mediastínicos mayores de 10 mm, en la cadena prevascular destaca linfonodo de 7 mm. Corazón de tamaño normal. No se evidencia derrame pericardico. Pequeño nódulo tiroideo derecho de 8 mm. Esqueleto torácico sin lesiones infiltrativas ni traumáticas. Litiasis vesicular.

Impresión diagnóstica:
Leve enfisema. Escasa ateromatosis cálcica aortocoronaria.